TC DE TÓRAX
ANTECEDENTES: Fibrosis pulmonar. No se dispone de exámenes previos para comparar.
HALLAZGOS: Tráquea y bronquios permeables. Extensas áreas de panalización bilateral periférica, de predominio en segmentos anteriores de los lóbulos superiores y lóbulo medio, con quistes exuberantes, algunas presentan nódulos de baja densidad adheridos a la pared, el mayor en el segmento basal posterior del lóbulo inferior derecho, de 11 mm. El pcanal de los lóbulos interiores presenta un límite neto con el pulmón sano. No se identifica áreas de condensación. No se observa derrame pleural. Corazón de tamaño normal. Aorta y tronco arterial pulmonar de calibre normal. Adenopatías mediastínicas e hiliares bilaterales de hasta 13 mm. No se identifica lesiones óseas destructivas.
IMPRESIÓN DIAGNÓSTICA: Enfermedad pulmonar intersticial con extensa panalización, con patrón compatible con UIP. La distribución del compromiso hace sospechar origen secundario (no idiopática). Nódulos endoluminales en los espacios quísticos, que pueden corresponder a una secreciones o a colonización fúngica. Adenopatías mediastínicas e hiliares.